Tomografía computada de tórax
Hallazgos: Árbol traqueo bronquial principal permeable. No se observa focos de condensación. Se identifican 5 nódulos vistos en examen previo, el mayor de 6 mm en el segmento basal anteromedial del lóbulo inferior izquierdo, que no han variado significativamente de tamaño. No han aparecido nuevos nódulos. No se observa derrame pleural ni pericárdico. Grandes vasos mediastínicos permeables, de calibre normal. Corazón de tamaño normal. Linfonodos mediastínicos de tamaño normal. Presencia de tejido tímico en el mediastino anterior. No se observan lesiones óseas traumáticas ni destructivas.
Impresión: Pequeños nódulos pulmonares bilaterales sin cambios respecto a examen previo.